HALLAZGOS: Tráquea y bronquios principales permeables, de calibre normal. Pulmones adecuadamente insuflados. Múltiples focos de vidrio esmerilado redondeados asociados a tenue retículo, con aspecto de empedrado, de predominio periférico que compromete ambos pulmones en todos sus segmentos. No se observan derrame pleural ni neumotórax. No se observa linfonodos mediastínicos mayores de 10 mm. Corazón de tamaño normal. No se observa derrame pericárdico. Placas calcificadas en vasos coronarios. Grandes vasos mediastínicos de trayecto y calibre normal. Esqueleto torácico sin lesiones infiltrativas ni traumáticas evidentes. Incidentalmente se identifica esteatosis hepática.
IMPRESIÓN: Hallazgos descritos son altamente sugerente neumonía por Covid 19. Ateromatosis coronaria. Esteatosis hepática.